Hallazgos:
Árbol traqueobronquial principal permeable. No se observan focos de condensación ni nódulos. Signos de fibrosis pulmonar caracterizado por patrón lineal reticular, bronquiolectasias por tracción y escasas áreas de panal de abeja, de predominio basal posterior, sin cambios significativos. No se observa derrame pleural. Grandes vasos mediastínicos de trayecto y calibre normales. Corazón de tamaño normal. Leve derrame pericárdico. No se observan linfonodos mediastínicos aumentados de tamaño. Estructura ósea sin lesiones.

Impresión:
Enfermedad pulmonar intersticial con signos de fibrosis, sin cambios con respecto a estudio previo.